HALLAZGOS:
Examen técnicamente adecuado, con buena opacificación de la arteria pulmonar y sus ramas. No se observan defectos de llene en el árbol arterial pulmonar compatibles con trombos. Tronco de la arteria pulmonar de 24 mm de diámetro. Cámaras cardiacas de tamaño conservado, con relación VD/VI < 1. Grandes vasos mediastínicos sin alteraciones. No se observan linfonodos mediastínicos aumentados de tamaño. Pericardio sin alteraciones. Árbol traqueo-bronquial principal permeable. Pulmones parcialmente insuflados. Se observa atelectasia de ambos lóbulos inferiores, sin imágenes sugerentes de tapones mucosos. No se observan imágenes de condensación. Esqueleto torácico sin lesiones.

IMPRESIÓN DIAGNÓSTICA:
Examen sin evidencias de tromboembolismo pulmonar. Atelectasia de ambos lóbulos inferiores.